TC DE TÓRAX

DESCRIPCIÓN DE HALLAZGOS:
Árbol traqueo bronquial principal permeable. Corazón levemente aumentado de tamaño en forma global. Leve derrame pericárdico con bolsillo mayor de 6 mm, de significativa menor cuantía respecto a estudio previo. Leve engrosamiento pericardico, sin calcificacion. Aorta y ramas supraaórticas principales permeables, de calibre conservado. Linfonodos mediastínicos sin alteraciones. No identifico focos de condensación. Atelectasia lineal subsegmentaria basal izquierda. No observo derrame pleural ni neumotórax. El examen en ventana ósea no demuestra hallazgos relevantes que consignar. Nódulo hipodenso tiroideo derecho de 5 mm de diámetro, sin cambios respecto a estudio previo.

IMPRESIÓN:
Leve derrame y engrosamiento pericárdico, de significativa menor cuantía respecto a estudio previo disponible.